Hallazgos: Árbol traqueo-bronquial principal permeable. Nódulos sólidos con halo en vidrio esmerilado localizados en el segmento lateral del lóbulo medio de 8 mm (imagen 208), dos língulares superiores de 7 y 5 mm (imagen 188), uno basal anteromedial de 8 mm (imagen 227) y otro último basal lateral derecho de 7 mm (imagen 231). Se asocian a la presencia de nódulos centrolobulillares en vidrio esmerilado, algunos confluentes y con morfología en árbol en brote, principalmente en língula. No se observa focos de condensación. No se identifica engrosamiento ni derrame pleural. Tampoco hay signos de neumotórax. Corazón de tamaño normal. Mínimo derrame pericárdico. No se observa engrosamiento pericárdico. Grandes vasos mediastínicos de trayecto y calibre conservados. Adenopatías mediastínicas paratraqueales y subcarinales de hasta 15 mm. También existen adenopatías paraesofágicas de hasta 20 mm, algunas retrocrurales. Catéter venoso yugular derecho con extremo distal en aurícula derecha. Leve enfisema y aumento de densidad del tejido celular subcutáneo supraclavicular derecho. Esqueleto torácico sin evidencia lesión ósea traumática ni destructiva.
Impresión: Opacidades nodulares bilaterales con halo en vidrio esmerilado, asociado a nódulos en vidrio esmerilado centrolobulillares y en árbol en brote con aspecto de un compromiso infeccioso. Considerar infección fúngica en el diagnóstico diferencial. Múltiples adenopatías mediastínicas, paraesofágicas, retrocrurales y retroperitoneales, que pueden estar en contexto de un síndrome linfoproliferativo.